TC DE TÓRAX
DESCRIPCIÓN DE HALLAZGOS: Árbol traqueo-bronquial principal permeable. Pulmones sin imágenes de condensación. Nódulo sólido subpleural en el segmento apical del lóbulo superior derecho, de 3 mm (imagen 38). Otro pequeño nódulo sólido de 3 mm en el lóbulo superior derecho (imagen 62). Atelectasias subsegmentaria basal derecha. Superficies pleurales y pericardio sin alteraciones. Corazón de tamaño normal. Grandes vasos mediastínicos de trayecto y calibre normales. No se observa linfonodos mediastínicos aumentados de tamaño. Esqueleto torácico sin lesiones destructivas ni infiltrativas evidentes.
IMPRESIÓN: Examen sin evidencias de compromiso traumático del tórax. Pequeños nódulos pulmonares derechos, indeterminados.